Descripción de hallazgos:
Vía aérea principal permeable, de paredes engrosadas en forma difusa, con secreciones en la vía aérea principal e impactaciones de la vía aérea periférica, algunas levemente hiperdensas en el lóbulo inferior derecho. Pequeñas bronquiectasias cilíndricas en el segmento posterior del lóbulo superior derecho. Opacidades en vidrio esmerilado mal definidas centrolobulillares confluentes en el segmento posterior del lóbulo superior derecho, anterior del lóbulo superior izquierdo y en el lóbulo inferior derecho, en este último asociadas a focos de relleno alveolar periféricos basales posteriores y laterales. Derrame pleural laminar derecho y moderado a izquierda, con densidad de agua y sin signos de organización, determina atelectasia casi completa del lóbulo inferior ipsilateral. Leve engrosamiento septal liso pulmonar bilateral. Aumento de calibre hasta 40 mm de la aorta ascendente. Calcificaciones parietales aórticas. El tronco arterial pulmonar es de calibre normal. Corazón levemente aumentado de tamaño, sin derrame pericárdico. Linfonodos mediastínicos prevasculares, paratraqueales superiores derechos e inferiores bilaterales, subaórticos, subcarinales, paraesofágicos e hiliares bilaterales aumentados de tamaño hasta 22 mm en la región subcarinal, la mayoría de ellos calcificados. Nódulo tiroideo ístmico con extensión a mediastino superior. Esqueleto torácico sin lesiones de tipo agresivo. Catéter tipo pigtail en el espacio pleural izquierdo posterolateral. Calcificaciones en ambos senos renales, sin dilatación de la vía urinaria.

Impresión:
Moderado derrame pleural izquierdo y laminar derecho. Signos de bronquiolitis infecciosa bilateral, de predominio derecho y pequeños focos de relleno alveolar derechos. Adenopatías hiliares y mediastínicas. Algunos signos de edema pulmonar. Leve dilatación de aorta ascendente. Nódulo tiroideo. Nefrolitiasis bilateral no obstructiva.